TC de tórax

Hallazgos:
Examen técnicamente adecuado, con buena opacificación de la aorta en su segmento torácico y abdominal. Calibre de aorta torácica en sus distintos segmentos, similar cuantía que en estudio previo. Vasos supraaórticos permeables Se identifica flap de disección adyacente al ostium de la arteria subclavia izquierda, extendiéndose hacia distal, hasta la arteria ilíaca común izquierda, de similar extensión que en el examen previo. Se identifica punto de reentrada hacia el lumen falso aproximadamente al inicio de la aorta descendente. Contenido hipodenso en el lumen falso compatibles con trombos. Placas de ateroma parcialmente calcificadas en lumen verdadero. Ateromatosis coronarias. Tronco de la arteria pulmonar de 27 mm, de diámetro. Corazón de tamaño normal. No se observa linfonodos mediastínicos mayores a 10 mm. Leve derrame pleural bilateral, mayor la derecha, con densidad en rango líquido. Leve cantidad de líquido pericárdico. Árbol traqueo-bronquial principal permeable Atelectasias pasivas parciales en los segmentos basales de ambos lóbulos inferiores Opacidades en vidrio esmerilado en los segmentos apicales de los lóbulos superiores, mayor a derecha, no visualizado en examen previo Esqueleto torácico sin lesiones traumáticas ni infiltrativas.

Impresión:
Disección aórtica tipo B sin cambios significativos en la región torácica. Leve derrame pleural bilateral. Opacidades en vidrio esmerilado en ambos ápices pulmonares, de aspecto inespecífico, que puede ser de origen inflamatorio. Ateromatosis aorta-coronaria